INFORME DE TC DE TÓRAX

DESCRIPCIÓN DE HALLAZGOS:
Árbol traqueo-bronquial principal permeable. Extenso compromiso en vidrio esmerilado bilateral asociado a escaso engrosamiento del intersticio periférico con leve predominio en las porciones declives y áreas de respeto subpleural. No se observan imágenes de condensación. Superficies pleurales y pericardio sin alteraciones. Corazón de tamaño normal. Grandes vasos mediastínicos de trayecto y calibre normales. Placas de ateroma calcificadas aórticas. El tronco de la arteria pulmonar mide 25 mm. Cateter venoso central yugyular derecho con extremo distal en aurícula derecha. Leve aumento en número de linfonodos mediastínicos con algunas adenopatías paratraqueales inferiores de hasta 10 mm. Enfisema del mediastino anterior, cervical y de partes blandas de la pared toráxica. Esqueleto torácico sin lesiones. Sonda enteral con extremo distal infradiagragmático.

IMPRESIÓN:
Extenso compromiso en vidrio esmerilado pulmonar bilateral que puede estar en contexto de distress respiratorio o patología infecciosa. Se sugiere controlar. Enfisema mediastínico, cervical y de partes blandas de la pared toráxica. Linfonodos mediastínicos aumentados de tamaño de aspecto inespecífico. Ateromatosis aórtica.